Hallazgos:
No se identifican defectos de llene en el árbol arterial bronquial compatibles con trombos. Tronco de la arteria pulmonar de calibre normal, mide 18 mm. Aorta torácica de calibre normal en todos sus segmentos, sin alteraciones parietales significativas. Troncos vasculares supraaórticos de configuración habitual, permeables y de calibre normal. Superficies pleurales sin alteraciones. Corazón de tamaño normal. Pericardio fino, sin derrame. Vía aérea central permeable No se identifican imágenes de condensación ni nódulos pulmonares de aspecto sospechoso. Pequeñas adenopatías paraesofágica de 8 mm y otra de 6mm en cadena mamaria interna derecha. Linfonodo paracardíaco anterior de 5 mm. No identifico otros linfonodos mediastínicos ni hiliares mayores de 10 mm. Numerosas adenopatías axilares y retropectorales bilaterales de morfología algo redondeada de hasta 12 mm. Adenopatías cervicales inferiores bilaterales de hasta 11mm. Esqueleto torácico sin lesiones de aspecto destructivo ni infiltrativo evidentes.

Impresión diagnóstica:
Adenopatías axilares, retropectorales y cervicales bajas bilaterales y en cadena mamaria interna derecha que pudieran ser de origen inflamatorio o neoplásico (linfoproliferativo).